TC de tórax

Hallazgos:
Vía aérea principal permeable. No se observa imágenes de condensación. Atelectasias subsegmentarias basales bilaterales. Derrame pleural marginal bilateral. Grandes vasos mediastínicos de trayecto y calibre conservados. Corazón de tamaño normal. Linfonodos mediastínicos de tamaño normal.

Impresión:
Atelectasias subsegmentarias basales posteriores bilaterales. Derame laminar bilateral.